TC de tórax
Hallazgos: Tráquea y bronquios principales permeables. Tubo endotraqueal bien posicionado, con extremo distal a 46 mm de la carina. Persiste hidroneumotórax anterior derecho, con discreta disminución del gas. Derrame pleural lateral y posterior derecho, con persistencia de burbujas de gas en su interior, con engrosamiento y realce de la pleural parietal, sin cambios significativos respecto a examen previo. Tubos de drenaje pleurales derechos, con extremos distales en el espacio pleural antero-medial del lóbulo superior derecho y otro en el segmento basal posterior, sin cambios de posición. Moderado derrame pleural izquierdo de menor cuantía que en examen previo, sin loculaciones, de densidad liquida. No se observa imágenes de condensación. Discreta reexpansión del lóbulo inferior izquierdo. Atelectasia parcial del lóbulo inferior derecho y del lóbulo medio, sin cambios significativos. Persiste engrosamiento septal liso. bilateral mayor a derecha. Sonda transesofágica y drenajes subxifoideos, con extremo distal en mediastino inferior, sin cambios de posición. No se observa colecciones en el mediastino. Remisión de enfisema de partes blandas torácica derecha. Corazón de tamaño normal. Leve derrame pericárdico. Aumento de atenuación del tejido celular subcutáneo de la pared torácica derecha. Resto del examen sin cambios significativos.
Impresión diagnóstica: Hidroneumotórax derecho, sin cambios significativos. Moderado derrame pleural izquierdo, de menor cuantía que en estudio previo. Leve derrame pericárdico. Cambios inflamatorios del tejido celular subcutáneo de la pared torácica derecha. Resto del examen sin cambios significativos.